Hallazgos:
Árbol traqueo-bronquial principal permeable. Pulmones adecuadamente insuflados, sin imágenes de condensación ni nódulos. Superficies pleurales y pericardio sin alteraciones. Corazón de tamaño normal. Grandes vasos mediastínicos de trayecto y calibre normales. Las adenopatías agrupadas la región cervical inferior izquierda descritas en estudio previo. Actualmente se ven representada por linfonodos de tamaño normal que no superan los 5 mm. (Imagen 10). La adenopatía adyacente a la vena cava superior no ha variado significativamente, alcanzando 10 mm en el eje corto (imagen 120). No se observan linfonodos mediastínicos aumentados de tamaño. Linfonodos axilares hasta 10 mm. Esqueleto torácico sin lesiones. Catéter reservorio en región pectoral derecha con extremo del catéter en vena cava superior.

Impresión diagnóstica:
Significativa disminución de tamaño de las adenopatías cervicales inferiores izquierdas. Estabilidad de adenopatía inespecífica adyacente a la vena cava superior.